Informe de TC de tórax

Hallazgos:
Traquea y bronquios principales permeables. Han disminuido las opacidades reticulares periféricas y el vidrio esmerilado subpleural en lóbulo medio y el lóbulo superior derecho. Actualmente predomina un patrón lineal subpleural, posiblemente cambios fibrosos. No se observan focos de condensación en este control. Nódulo calcificado de 5 mm en la periferia del lóbulo medio, benigno, sin cambios. No se observan imágenes de condensación ni otros nódulos sospechosos. No se observa derrame pleural. Corazón de tamaño normal. Pericardio sin alteraciones. Grandes vasos mediastínicos de calibre y trayecto conservado. No se observan linfonodos mediastínicos aumentados de tamaño. Esqueleto torácico sin lesiones óseas destructivas. Cambios quirúrgicos mamarios derecho.

Impresión:
Signos de neumonitis actínica cortical en lóbulo medio y parte del lóbulo superior derecho de menor cuantía que en examen previo.